Informe de TC de tórax
Hallazgos: Vía aérea principal permeable. No se observan focos de condensación ni nódulos mayores a 4 mm. Banda parenquimatosa, bronquiectasia por tracción y nódulos calcificados en el segmento superior del LII de aspecto residual. No se observa derrame pleural ni neumotórax. Silueta cardiaca de tamaño normas. Vasos mediastínicos de calibre y trayecto conservados. No se observan linfonodos mediastinicos e hiliares aumentados de tamaño. Esqueleto óseo sin alteraciones.
Impresión: Atelectasia retráctil de aspecto residual en el LII.